Informe de TC de tórax

Descripción de hallazgos:
Examen técnicamente adecuado, con buena opacificación de aorta. Raíz aórtica y aorta ascendente de calibre y trayecto conservado. Disección aórtica conocida tratada con endoprótesis, que va desde el origen de arteria subclavia izquierda hasta la aorta descendente torácica, a nivel del 10º cuerpo vertebral. No se identifican áreas de fuga ni extravasación de contraste. Actualmente el lumen falso se encuentra trombosado. Aorta abdominal de calibre conservado, con flap de disección que se extiende hasta la arteria ilíaca común izquierda, con ambos lúmenes permeables, sin cambios. Puente carotídeo-subclavio izquierdo permeable, sin alteraciones. No se identifican defectos de llene en el árbol arterial pulmonar sugerentes de trombos. Cavidades cardíacas de tamaño conservado. Pericardio sin alteraciones. Tronco de la arteria pulmonar de 23 mm de diámetro. Árbol traqueobronquial principal permeable. Se ha instalado un tubo endotraqueal, con extremo distal insinuado en bronquio principal derecho. No se observan focos de condensación ni nódulos sospechosos. Atelectasias segmentarias basales bilaterales, con areas hipodensas perifericas inespecificas. Leve derrame pleural bilateral. No se identifican linfonodos mediastínicos aumentado de tamaño. Esqueleto torácico sin alteraciones.

Impresión:
Disección aórtica Standford B conocida tratada, sin alteraciones evidentes. Atelectasia segmentarias basales bilaterales. Leve derrame pleural bilateral.